Informe de TC de tórax

Hallazgos:
Tubo de traqueostomía bien situado. Tráquea y bronquios principales permeables. Pulmones hipoinsuflados y con algunos artefactos de movimiento. No se observan focos de condensación. Atelectasia parcial de los segmentos basales del lóbulo inferior izquierdo adyacente al diafragma y banda gruesa atelectásica en este mismo lóbulo.. Atelectasia parcial del lóbulo medio. Pequeño nódulo de 2 mm en el segmento apicoposterior de lóbulo superior izquierdo (imagen 90), sin cambios. Otros pequeños nódulos calcificados benignos. No se observa derrame pleural. Leve cantidad líquido pericárdico. Corazón de tamaño conservado. Grandes vasos mediastínicos de trayecto normal. Dilatación de la aorta ascendente, que alcanza los 43 mm. Placas de ateroma parcialmente calcificadas en aorta y ramas supraaórticas. Marcapasos en hemitórax superior izquierdo con electrodos en ventrículo derecho y orejuela derecha.

Impresión diagnóstica:
Pequeño nódulo pulmonar del lóbulo superior izquierdo, sin cambios. Dilatación de aorta ascendente. Ateromatosis aórtica.